Hallazgos:
Vía aérea principal permeable. Bronquiectasias cilíndricas en lóbulos inferiores y medio, sin cambios. Nódulos pulmonares en control sin cambios. El de mayor tamaño localizado del segmento basal posterior del lóbulo inferior derecho, mide 12 mm con un volumen estimado de 0,781 cc (previamente 0,787 cc), sin cambios significativos. No se han agregado nuevos nódulos. No se observa focos de condensación ni derrame pleural. Corazón de tamaño normal. No se observa derrame pericárdico. Grandes vasos mediastínicos de trayecto y calibre normal. Calcificaciones parietales de la aorta. No se observan linfonodos aumentados de tamaño. Esqueleto torácico sin lesiones destructivas.

Impresión diagnóstica:
Nódulos pulmonares en seguimiento sin cambios. Bronquiectasias bilaterales. Ateromatosis aórtica.